TC de tórax
Descripción de hallazgos: Examen técnicamente adecuado, con buena opacificación de la arteria pulmonar y sus ramas. Defecto de llene compatible con trombo agudo en el centro del origen de las ramas para el segmento apical y para el anterior del lóbulo superior derecho, con extensión a alguna ramas subsegmentarias, que genera dilatación focal de vaso comprometido. Tronco de la arteria pulmonar de calibre aumentado, mide 31 mm de diámetro. Cámaras cardiacas de tamaño conservado, con relación VD/VI < 1. Aorta de calibre normal. No se observan linfonodos mediastínicos ni hiliares aumentados de tamaño. Derrame pleural alminar bilateral.. Árbol traqueo-bronquial principal permeable. Pulmones hipoinsuflados, sin imágenes de condensación sugerentes de infarto. Presenta leve mayor densidad en vidrio esmerilado segmentos basales posteriores, probablemente por hipoventilación. Esqueleto torácico sin lesiones traumáticas o destructivas.
Impresión diagnóstica: Signos de tromboembolismo pulmonar agudo segmentario, con signos de hipertensión pulmonar.